Tomografía computada de tórax

Descripción de hallazgos:
Traquea y bronquios permeables, de calibre normal. No se observan focos de condensación ni nódulos sospechosos. Bandas atelectásicas basales bilaterales, mayor a izquierda. Leve derrame pleural izquierdo. Engrosamiento nodular en la superficie pleural, de distribución parchada, de hasta 1.4 cm de grosor, con densidad de partes blandas, luego del uso de contraste endovenoso. Algunas de estas lesiones tienen centro hipodenso, lo que puede corresponder a derrame loculado o necrosis. Grandes vasos del mediastino de calibre y trayecto conservado Corazón de tamaño normal. Linfonodos hiliares izquierdos y de la ventana aorto-pulmonar, levemente aumentado de tamaño. No se observan adenopatías cervicales inferiores o axilares. No se identifican lesiones óseas.

Impresión diagnóstica:
Leve derrame pleural izquierdo. Engrosamiento nodular y nódulos de la superficie pleural izquierda que no son esperables como residuales de un empiema y plantean la posibilidad de enfermedad neoplásica vs TBC. Se sugiere considerar estudio histológico.